TC de tórax
Hallazgos: Tráquea y grandes bronquios permeables, escasas secreciones adosadas a la pared de la tráquea. Pulmones adecuadamente insuflados, presentando opacidades centrolobulillares en ambos lóbulos inferiores, sugerente de bronquiolitis. Imágenes de impactación mucosa en ambas bases pulmonares. En el seno costofrénico izquierdo hay consolidación nodular de 13 mm (imagen 290) que impresiona como foco neumónico. Corazón aumentado de tamaño, calcificación severa de la válvula aórtica, calcificación leve de la válvula mitral. La aorta torácica y arterias coronarias muestran moderada calcificación. Se observan oclusión por trombosis antigua no recanalizada del tronco venoso braquiocefálico derecho con extensas colaterales por la pared torácica y perivertebrales. En el tronco venoso izquierdo y la vena cava superior son permeables. No se demostró linfoadenopatías hiliares ni mediastínicas. En el esqueleto torácico no se demostró lesión destructiva.
Impresión: Oclusión del tronco braquiocefálico derecho. Ateromatosis cálcica aortocoronaria. Esclerosis cálcica avanzada de la válvula aórtica, muy probable estenosis aórtica significativa. Consolidación nodular del lóbulo inferior izquierdo sugerente de foco neumónico, se sugiere controlar. Fenómenos inflamatorios de la vía aérea.